Descripción de hallazgos:
Aorta permeable, de calibre normal, con placas calcificadas en su pared. Ateromatosis calcica coronaria. Arteria puomonar aumentada de calibre, mide 3,5 cm. Corazón de tamaño normal en limite maximo. Calcificación del plano valvular mitral. No se observan adenopatias mediastínicas. Linfoadenopatía hiliar derecha, de 18mm. Tráquea y bronquios principales permeables y de calibre normal, con calcificaciones parietales. Persisten sin cambios significativos las opacidades en vidrio esmerilado en ambos pulmones especialmente en las regiones centrales, hallazgo inespecífico. Se ha hecho mas confluente imagen de relleno alveolar en el segmento superior del lobulo inferior derecho, que pudiese ser de etiologia infecciosa. Algunos septos engrosados que sugieren cierto grado de edema intersticial. Atelectasia de segmentos basales izquierdos, sin cambios significativos. Leve derrame pleural bilateral sin variaciones.

Impresión:
Leve derrame pleural bilateral y condensacion atelectasicas izquierda, sin variaciones. Persisten de similares caracteristicas opacidades en vidrio esmerilado bilaterales que se han hecho confluente en lobulo inferior derecho, y que pudiesen estar en el contexto de proceso infeccioso en evolucion. Linfoadenopatia hiliar derecha. Signos de hipertension pulmonar. Siignos de edema intersticial. Calcificaciones valvulares mitrales. Ateromatosis aórtica y de arterias coronarias.